Informe de TC de tórax
Antecedentes: Disnea en estudio, sospecha de tromboembolismo pulmonar. Se cuenta con tomografía de 4 horas antes.
Hallazgos: Adecuado contraste de la arteria pulmonar y sus ramas. No se observa defectos de llene sugerentes de trombos. Tronco de la arteria pulmonar de calibre normal. Resto sin variaciones respecto a examen reciente.